TC de tórax

Hallazgos:
Examen técnicamente adecuado, con buena opacificación de la arteria pulmonar y sus ramas. No se observan defectos de llene en el árbol arterial pulmonar compatibles con trombos. Tronco de la arteria pulmonar de 26 mm de diámetro. Cámaras cardiacas de tamaño conservado, con relación VD/VI < 1. Pericardio sin alteraciones. Grandes vasos mediastínicos sin alteraciones. No se observan linfonodos mediastínicos aumentados de tamaño. Árbol traquebronquial principal permeable. Derrame pleural bilateral de leve cuantía. Atelectasias pasivas bilaterales de los segmentos basales posteriores de ambos lóbulos inferiores, mayor derecha. Pulmones adecuadamente insuflados, sin imágenes de condensación. Nódulo sólido de 5 mm en el segmento superior del lóbulo inferior izquierdo (imagen 106), inespecífico. Nódulo sólido de 3 mm en el segmento inferior de la língula (imagen 276), inespecífico. Esqueleto torácico sin lesiones. Aumento de la cifosis dorsal. Ascitis y signos de carcinomatosis peritoneal.

Impresión:
Examen sin evidencias de tromboembolismo pulmonar. Derrame pleural bilateral leve asociado atelectasias pasivas de los segmentos basales posteriores. Nódulos pulmonares izquierdos inespecíficos. Aumento de la cifosis dorsal.